TC de tórax

Descripción de hallazgos:
Adecuada opacificación de la arteria pulmonar y sus ramas. No se observan defectos de llene en el árbol arterial pulmonar compatibles con trombos. Tronco de la arteria pulmonar de calibre aumentado, mide 32 mm. Ramas pulmonares segmentarias de calibre aumentado. Cámaras cardíacas de tamaño aumentado, con relación VD/ VI menor a 1. Calcificación de arterias coronarias. Dilatación de la raíz aórtica con diámetro de hasta 42 mm. Ateromatosis cálcica de la raíz aórtica , arco aórtico y aorta descendente. No se observa derrame pericárdico. Catéter de hemodiálisis izquierdo con extremo distal en posición anómala, ubicado en vena ácigos. No se observan trombos adheridos. Vena yugular interna y subclavia derecha y calibre normales, sin evidencia de trombosis ni estenosis. Pequeño trombo periférico en el tronco venoso braquiocefálico derecho y pequeñas calcificaciones adyacentes compatible con secuela de trombosis previa, que disminuye levemente calibre vascular a este nivel. Vena yugular interna izquierda y subclavia izquierda permeables. No se observa derrame pleural. Placas pleurales calcificadas basales izquierdas. No se observa linfonodos mediastínicos aumentados de tamaño. Árbol traqueo-bronquial principal permeable. No se observan focos de condensación. Un nódulo de 4 mm en segmento anterior de lóbulo superior izquierdo (imagen 91). Patrón de atenuación en mosaico, con áreas de menor atenuación y disminución del calibre de los vasos. Densidades lineales irregulares pleuroparenquimatosas apicales de aspecto residual. Enfisema centrolobulillar aislado. Esqueleto torácico sin lesiones traumáticas ni destructivas. Lesión nodular con realce heterogéneo en el lóbulo tiroideo izquierdo, que mide 28 x 31 mm Dos lesiones focales hepáticas en segmento IV, de 22 mm y en segmento II- III de 17 mm , con realce homogéneo de fase arterial, que se homogenizan en fase venosa. Al menos tres lesiones esplénicas hipodensas, la de mayor tamaño mide 15 mm Signos de daño renal crónico bilateral, con múltiples imágenes nodulares de aspecto quístico.

Impresión diagnóstica:
Trombo aspecto crónico en el tronco venoso braquiocefálico derecho con leve estenosis a este nivel. Catéter de hemodiálisis en posición anómala. Signos tomográficos de hipertensión pulmonar. Nódulo pulmonar izquierdo naturaleza indeterminada. Ateromatosis aorto-coronaria de de vasos supraaórticos. Dilatación de la raíz aórtica. Lesiones focales sugerentes de hiperplasia nodular focal. Lesiones esplénicas de naturaleza indeterminada.